Antecedentes: Neumopatía en estudio, portador de válvula protésica aórtica. Se cuenta con examen del 20 de agosto de 2018.
Descripción de hallazgos: Vía aérea principal permeable. Se han hecho evidentes extensos focos de vidrio esmerilado peribroncovasculares en el pulmón izquierdo, principalmente en el lóbulo superior y, en menor medida, en el lóbulo superior derecho. Persiste derrame pleural bilateral moderado, mayor a derecha, con densidad de agua y sin signos de loculación. No se observa neumotórax. Discreto engrosamiento septal liso pulmonar de predominio derecha. Grandes vasos mediastínicos permeables y de calibre normal, con calcificaciones parietales en la aorta. Marcapasos en hemitórax anterior izquierdo, con extremos de electrodos en orejuela derecha y tercio apical del VD. Raíz aórtica sin cambios. No se observa derrame pericárdico ni colecciones mediastínicas. Adenopatías paratraqueales inferiores derechas, subcarinales y subaórticas de hasta 23 mm, sin cambios. Electrodos epicárdicos. Alambres de esternotomía continuos. Fracturas costales inferiores izquierdas antiguas.
Impresión: Focos de vidrio esmerilado pulmonares bilaterales de predominio a izquierda, que pueden ser origen inflamatorio - Infeccioso. Moderado derrame pleural bilateral mayor a derecha. Adenopatías mediastínicas sin cambios. Resto sin variaciones.